Tomografía computada de tórax
Hallazgos: Árbol traqueo-bronquial principal permeable. Condensación-atelectasia casi completa de ambos lóbulos inferiores y parcial del segmento posterior del lóbulo superior derecho y del ápico-posterior del LSI, que impresiona de mayor magnitud respecto a estudio previo. Persiste el derrame pleural bilateral, actualmente ambos de moderada cuantía. Pericardio sin alteraciones. Cardiomegalia global. Electrodos de marcapasos bicameral con extremos distales en aurícula y ventrículo derechos y generador de marcapasos en pectoral izquierdo. Ateromatosis coronaria.. Dilatación aneurismática de la aorta ascendente y descendente torácica, mide hasta 41 y 36 mm de diámetro respectivamente. Resto de los grandes vasos mediastínicos de trayecto y calibre normal. Leve ateromatosis aórtica y del l arco aórtico. No se observan linfonodos mediastínicos aumentados de tamaño. Esqueleto torácico sin lesiones. Incidentalmente se evidencian múltiples lesiones hepáticas de aspecto quísticas. También se identifica en el riñón izquierdo adelgazamiento cortical y quistes renales de hasta 45 mm.
Impresión: Condensación-atelectasia de ambos lóbulos inferiores. Persiste en el derrame pleural bilateral, actualmente ambos de moderada cuantía. Cardiomegalia. Ateromatosis aortocoronaria. Quistes hepáticos y renales izquierdos. Signos de nefropatía crónica renal izquierda.